INFORME DE TC DE TÓRAX
DESCRIPCIÓN DE HALLAZGOS: Baja de peso en estudio. Hallazgos. Vía aérea principal permeable. No se observa condensaciones ni nódulos pulmonares de carácter sospechoso. Tampoco derrame pleural. Tiroides aumentada de tamaño, con nódulos hipodensos en el istmo y lóbulo izquierdo. Grandes vasos mediastínicos permeables y de calibre normal. Corazón de tamaño normal. No se observa derrame pericárdico. Tampoco adenopatías. Sin lesiones óseas de carácter agresivo.
IMPRESIÓN: Bocio nodular.